TC DE TÓRAX
DESCRIPCIÓN DE HALLAZGOS: Arbol traqueobronquial principal permeable. Enfermedad pulmonar intersticial caracterizada por opacidades reticulares intralobulillares, asociada a abundantes quistes confluentes en areas de panalización, bronquiectasias de tracción, engrosamiento de los septos interlobulillares, líneas e interfases irregulares, en comparación a examen previo se observa significativa progresión de la fibrosis, especialmente en las bases pulmonares. No se observa derrame pleural. Grandes vasos mediastínicos de trayecto y calibre normal, con discretas calcificaciones parietales en arco aórtico. Corazón de tamaño normal. Sin derrame pericárdico. Adenopatías mediastínicas pretraqueales, paraaórticas y en ventana aortopulmonar de hasta 15 mm de diámetro menor.
IMPRESIÓN: Enfermedad pulmonar difusa fibrosa con progresión evidente al comparar con examen previo, su patrón es consistente con UIP.